Hallazgos:
Árbol traqueo-bronquial principal permeable. Opacidades reticulares periféricas bilaterales de predominio basal, asociadas a bronquiectasias y bronquiolectasias por tracción, con incipiente panalización en lóbulos inferiores, principalmente a derecha. Se aprecia además áreas de atenuación en mosaico principalmente en las bases. No se identifican imágenes de condensación ni nódulos sospechosos. Superficies pleurales y pericardio sin alteraciones. Corazón de tamaño normal. Aorta torácica de calibre y trayecto conservados en todos sus segmentos. Ateromatosis cálcica aortica y de troncos supraaórticos. Tronco de la arteria pulmonar mide 23 mm de diámetro. Resto de los grandes vasos mediastínicos de trayecto y calibre normales. Adenopatias subcarinales de hasta 15 mm en su eje menor. Hernia hiatal por deslizamiento Esqueleto torácico sin lesiones.

Impresión diagnóstica:
Enfermedad pulmonar intersticial difusa, con signos de fibrosis y elementos de inconsistencia UIP (mosaico). Considerar neumonitis por hipersensibilidad crónica. Estudiar en forma dirigida. Adenopatías subcarinales, inespecificas. Ateromatosis aortica y de troncos supraaórticos. Hernia hiatal por deslizamiento.